Tomografía computada de tórax
Hallazgos: Tráquea y bronquios principales permeables. Bandas atelectásicas basales izquierdas. No se observan focos de condensación. Nódulo sólido poligonal de 2 mm en segmento basal anterior del LID (imagen 165), con características de linfonodo intrapulmonar sin cambios. Ya no es visible el pequeño nódulo de la língula. No han aparecido otros nódulos pulmonares. Superficies pleurales sin alteraciones. Corazón de tamaño normal. No se identifica derrame pericárdico. Grandes vasos mediastínicos permeables y de calibre normal. Drenaje venoso pulmonar anómalo parcial del lóbulo superior derecho al aspecto posterolateral de la vena cava superior, ya conocido. No se observan linfonodos mediastínicos, hiliares ni axilares aumentados de tamaño. Nódulo mamario izquierdo parcialmente calcificado de 7 mm. Calcificaciones mamarias bilaterales, algunas de aparición izquierda. Reservorio de quimioterapia pectoral derecho con el extremo distal del catéter en vena cava superior. Esqueleto torácico sin lesiones óseas destructivas. Calcificación adyacente la cabeza humeral derecha sin cambios.
Impresión: Sin evidencia diseminación secundaria. Calcificaciones mamarias bilaterales, algunas de reciente aparición. Resto del estudio sin cambios significativos que consignar.